Descripción de hallazgos: Derrame pleural izquierdo severo asociado a engrosamiento nodular del plano de la pleura parietal, que alcanza espesores de hasta 20 mm, hacia el receso costofrénico anterior y posterior. A derecha se observa pequeñas placas pleurales no de aspecto nodular, y algunas calcificadas en la superficie diafragmática y lateral. Árbol traqueo bronquial principal permeable. Atelectasia pasiva del lóbulo inferior y parte del lóbulo superior izquierdo, determinada por el derrame ya descrito. En el campo pulmonar derecho no se encontró nódulos. Adenopatías mediastínicas calcificadas en la región subcarinal. Aorta y arteria pulmonar de calibre normal. Corazón de tamaño normal. No observo derrame pericárdico. Esófago torácico de calibre y trayecto habitual, línea de sutura por gastrectomía en esófago distal.
Impresión: Extenso derrame pleural, de aspecto neoplásico, que ocupa el hemitórax izquierdo.